TC DE TÓRAX
HALLAZGOS: Los nódulos y masas pulmonares visibles en estudio previo no presentan cambios de tamaño. La mayor de ellas se ubica en el lóbulo inferior derecho, mide 43 mm de diámetro mayor. No se observan focos de condensación o derrame pleural. Corazón y grandes vasos sin variaciones. Persisten las masas mediastínicas e hiliares bilaterales, con un leve mayor tamaño que en estudio previo, no mayor de 2 mm. No se observan lesiones óseas.
IMPRESIÓN DIAGNÓSTICA: Masas y nódulos pulmonares bilaterales sin cambios. Discreto aumento de tamaño de las adenopatías mediastínicas.